Tomografía computada de tórax

Hallazgos:
Vía aérea principal permeable. Han disminuido las imágenes lineales endoluminales y de la superficie mucosa laringotraqueales descritas previamente. Persiste el engrosamiento parietal laríngeo y de la tráquea, especialmente de su tercio superior, con discreto aumento de densidad del tejido adiposo circundante. Traqueostomía bien posicionada. Resolución casi completa de las opacidades en vidrio esmerilado pulmonares derechas, persistiendo algunas peribroncovasculares en el segmento posterior del lóbulo superior. Las opacidades en vidrio esmerilado de los segmentos basales del lóbulo inferior izquierdo se ha hecho más confluentes y levemente más extensas. No se observa derrame pleural ni neumotórax. Grandes vasos mediastínicos permeables y de calibre conservado. Corazón de tamaño normal. No se observa adenopatías mediastínicas ni hiliares. Esqueleto sin lesiones destructivas.

Impresión diagnóstica:
Leve aumento de las opacidades en vidrio esmerilado del lóbulo inferior izquierdo y resolución casi completa de las opacidades pulmonares derechas. Disminución del compromiso de aspecto inflamatorio mucoso laringotraqueal. Resto sin variaciones significativas.